Tomografía computada de tórax

Hallazgos:
Tráquea y grandes bronquios permeables de calibre normal. Pulmones insuflados, de volumen y arquitectura conservados. Bandas de atelectasia en ambas bases. En el mediastino no se demostró adenopatías, corazón y grandes vasos de calibre y trayecto normal. No observo alteraciones en la pleura, ni en pericardio.

Impresión diagnóstica:
Sin evidencia de diseminación torácica.